Informe de TC de tórax

Descripción de hallazgos:
Examen técnicamente adecuado, con buena opacificación de la arteria pulmonar y sus ramas. No se observan defectos de llene en el árbol arterial pulmonar compatibles con trombos. Tronco de la arteria pulmonar de 25 mm de diámetro. Cámaras cardiacas de tamaño conservado, con relación VD/VI < 1. Calcificaciones coronarias y valvular aórtica. Pericardio sin alteraciones. Aorta de calibre normal. Ateromatosis cálcica aórtica y de vasos supra aórticos. Linfonodos mediastínicos paratraqueales inferiores derechos e hiliares derechos aumentados de tamaño hasta 11 mm. Leve derrame pleural bilateral mayor a izquierda con componente intracisural a derecha. Árbol traqueo-bronquial principal permeable. Atelectasias subsegmentarias bibasales. Pulmones adecuadamente insuflados, sin imágenes de condensación ni nódulos. Esqueleto torácico sin lesiones traumáticas ni infiltrativas evidentes.

Impresión:
Examen sin evidencias de tromboembolismo pulmonar actual. Leve derrame pleural bilateral. Linfonodos mediastínicos e hiliares aumentados de tamaño. Ateromatosis cálcica aorto-coronaria y de vasos supra aórticos.